TC de tórax
Descripción de hallazgos: Aorta ascendente levemente dilatada, mide hasta 40 mm, sin cambios. Prótesis valvular aórtica. La aorta torácica descendente de trayecto tortuoso con un aneurisma tratado con endoprótesis cuyo extremo proximal esta bajo el istmo y el distal a nivel de D11, sin cambios y sin signos de endofugas. Importante dilatación aneurismática de la aorta descendente distal, parcialmente trombosado con diámetro máximo de 10 cm, de mayor diámetro que en estudio de Septiembre (medía 8,4 cm) y leve mayor diámetro en estudio de 9 de noviembre. El trombo presenta una tenue hiperdensidad periférica en los cortes sin contraste, sin embargo no se observa activo paso de medio de contraste así el trombo como se observaba en estudio anterior. Adyacente al hiato aórtico también se observa dilatación aneurismática con trombosis parcial de 51 mm, sin variaciones. Corazón de tamaño aumentado, con relación VD/VI menor a 1. Tráquea con mínimo contenido partes blandas, sugerentes de secreciones. Atelectasia parcial del lóbulo inferior izquierdo. Opacidades nodulares centrolobulillares de predominio en lóbulos superiores sin variaciones significativas. Se mantiene el leve engrosamiento septal liso de predominio en lóbulos superiores. Leve derrame pleural izquierdo y derrame pleural marginal derecho. No se observa derrame pericárdico. Linfonodos mediastínicos de tamaño normal. Suturas esternales metálicas, continúas. Catéter venoso central subclavio derecho con extremo distal en vena cava superior. Marcapasos implantado región pectoral izquierda con cables continuos cuyos extremos distales se encuentran en orejuela derecha y ventrículo derecho No se observan lesiones infiltrativas en el estudio torácico.
Impresión diagnóstica: Aneurisma de aorta descendente distal parcialmente trombosado, de discreto mayor tamaño que en estudio previo y con el signo de la semiluna hiperdensa que puede estar relacionado con una rotura inminente. Resolución del sangramiento activo intratrombótico. Aneurisma de aorta descendente tratado con endoprótesis. Opacidades nodulares centrolobulillares sin cambios significativos respecto estudio previo. Atelectasia del lóbulo inferior izquierdo. Leve derrame pleural izquierdo.